TC de tórax

Hallazgos:
Aorta torácica de calibre y trayecto conservados en todos sus segmentos. Placas ateromarosa calcificada de la raíz aórtica y parcialmente calcificadas de la arco aórtico y aorta descendente, que se extienden hacia los vasos supraaórticos. Placa ateromatosa cálcica en el tronco coronario izquierdo. Medidas de la aorta: Segmento Medida (mm) Anillo valvular aórtico 22 x 18 Porción sinusal 29 x 29 x 27 Unión sino-tubular 21 x 26 Aorta ascendente proximal 28 Aorta ascendente distal 30 Arco aórtico transverso 28 Arco aórtico distal 23 Istmo 22 Aorta descendente 24 Aorta infradiafragmática 21 Aorta a la altura del tronco celíaco 20 Aorta a la altura de la arteria mesentérica superior 19 Aorta a la altura de las arterias renales 18 Aorta infrarrenal 16 Tronco de la arteria pulmonar de 28 mm de diámetro. Corazón de tamaño normal. Linfonodos mediastínicos de tamaño normal. Superficies pleurales y pericardio sin alteraciones. Árbol traqueo-bronquial principal permeable. Pulmones sin imágenes de condensación ni nódulos sospechosos. Pequeños nódulos pulmonares derechos hasta 3 mm. Esqueleto torácico sin lesiones. Cambios degenerativos de la columna dorsal. Pequeña hernia de Bochdaleck derecha, de contenido adiposo.

Impresión:
Ateromatosis de aorta torácica, coronaria y de vasos supraaórticos.